Descripción de hallazgos: Tráquea y bronquios fuentes de trayecto y calibre conservado, permeables. No se identifican linfonodos mediastínicos, hilares ni axilares mayores de 10 mm. Corazón y grandes vasos de aspecto tomográfico normales. No hay signos de derrame pericárdico. Volúmenes pulmonares normales. No se observan áreas de condensación, opacidades en vidrio esmerilado ni masas. Nódulos pulmonares de naturaleza indeterminada, visibles en segmento anterior del lobulo superior izquierdo y segmento basal lateral del lobulo inferior izquierdo, de 3,6 y 5 mm de diámetro respectivamente. Fenómenos hipoventilatorios en ambas bases pulmonares. No hay signos de derrame pleural ni neumotórax.